Tomografía computada de tórax

Hallazgos:
Árbol traqueo-bronquial principal permeable. Pulmones sin imágenes de condensación. Algunos pequeños nódulos pulmonares bilaterales menores de 3 mm, sin cambios significativos. Opacidad nodular de 6 mm en el LM, sin variaciones. Leve enfisema centrolobulillar. Quistes pulmonares derechos de hasta 10 mm, con contenido aéreo, sin cambios. Superficies pleurales y pericardio sin alteraciones. Corazón de tamaño normal. Grandes vasos mediastínicos de calibre y trayecto normales. Dilatación arterias bronquiales desde la aorta descendente proximal, de hasta 43 mm. No se observa linfonodos mediastínicos aumentados de tamaño. No se observa adenopatías axilares ni de las cadenas mamarias. Esqueleto torácico sin lesiones destructivas ni infiltrativas evidentes. Pequeñas hernias diafragmáticas posteriores con contenido adiposo. Signos de mastectomía izquierda. Lesiones focales hepáticas estables.

Impresión:
Leve enfisema y quistes pulmonares derechos, sin cambios. Pequeños nódulos pulmonares bilaterales, inespecíficos y sin variaciones. Dilatación de arterias bronquiales. Resto del examen sin cambios significativos.